Tomografía computada de tórax

Hallazgos:
Tubo traqueal bien posicionado. Tráquea y bronquios principales permeables. Pulmones hipo insuflados, atelectasia pasiva compresiva del aspecto posterior de ambos campos pulmonares. Pequeños focos de relleno alveolar parcial en lóbulo superior izquierdo. Derrame pleural de moderada cuantía en ambas bases. Calcificación coronaria severa, calcificación severa del arco aórtico y aorta descendente. Adenopatías paratraqueales superiores e inferiores. Corazón aumentado de tamaño. Las imágenes de abdomen superior muestran la ascitis perihepática. Crecimiento difuso de la glándula tiroides. No observo neumotórax, ni neumomediastino.

Impresión:
Atelectasia pasiva parcial de ambos lóbulos inferiores. Derrame pleural bibasal. Ascitis leve. Ateromatosis calcificada severa aórtica y coronaria. Cardiomegalia. Adenopatías mediastínicas. Bocio.